Hallazgos: Árbol traqueobronquial principal permeable. Opacidad de relleno alveolar multifocal bilateral de predominio perihiliar y en ambos lóbulos superiores, que han aumentado comparar con estudio previo. Persiste el patrón micronodular difuso sin cambios. Derrame pleural de moderada cuantía, con distribución homogénea en lóbulos inferiores, el derecho ha disminuido con respecto a estudio previo , mientras que el izquierdo ha aumentado. Catéter de pleurostomía percutáneo a derecha bien posicionado. Adecuada permeabilidad de vena cava superior e inferior. Adenopatías mediastínicas multicompartimental, adenopatía necrótica supraclavicular derecha. Corazón y vasos mediastino de calibre y trayecto conservados, dilatación del tronco de arteria pulmonar . Árbol traqueobronquial principal permeable. Sonda enteral por esófago con extremo distal a nivel gástrico.
Impresión: Progresión de la opacidades de relleno alveolar bilateral. Persistencia patrón micronodular compatible con tuberculosis miliar. Aumento derrame izquierdo y disminución de derrame pleural derecho. Adenopatías mediastínicas, y supraclavicular derecha según lo descrito. Signos de hipertensión pulmonar.